TC DE TÓRAX

HALLAZGOS:
Árbol traqueo-bronquial principal permeable. No se observa imágenes de condensación. Nódulo sólido de bordes espiculados, de 15 x 11 mm, en el segmento posterior del LID (imagen 212). Enfisema paraseptal leve. Atelectasia lineal subsegmentaria del LII. Superficies pleurales y pericardio sin alteraciones. Corazón de tamaño normal. Grandes vasos mediastínicos de trayecto y calibre normal. Ateromatosis del arco aórtico, y de las arterias coronarias. Adenopatías hiliares bilaterales de hasta 9 mm a derecha y 8 mm a izquierda. Mediastínicas paratraqueales superiores hasta 11 mm, subcarinales hasta 14 mm, paracardíacas derecha de 9 mm, paraesofágica de 9 mm y en cadenas mamarias internas, a derecha de hasta 7 mm. Cambios degenerativos de la columna dorsal y de las articulaciones glenohumerales. No se observa lesiones traumáticas ni infiltrativas evidentes.

IMPRESIÓN:
Adenopatías hiliares, mediastínicas, paracardíacas y en cadena mamaria interna derecha. Nódulo en LID, de aspecto neoplásico, no pudiendo precisar si se trata de una lesión primaria o secundaria. Enfisema pulmonar leve.